ANTECEDENTES:
Neumonía adquirida en la comunidad, derrame pleural izquierdo.

HALLAZGOS:
Vía aérea principal permeable, con secreciones en el lumen de la tráquea. Impactación mucosa nodular de 2 mm en el segmento anterior del lóbulo superior derecho. No se observa focos de condensación. Atelectasia casi completa del lóbulo inferior izquierdo y atelectasias subsegmentarias del lóbulo inferior derecho y língula. No se observa nódulos pulmonares de carácter sospechoso. Moderado derrame pleural izquierdo, sin loculación, con leve engrosamiento difuso y realce de la pleura. Grandes vasos mediastínicos permeables y de calibre normal. Corazón de tamaño normal, no se observa derrame pericárdico. No se observa adenopatías según criterio de tamaño, pequeño linfonodo retrotraqueal de 7 mm, inespecífico. Pequeño nódulo hipodenso tiroideo izquierdo. Sin lesiones óseas de carácter agresivo. Nódulo hipodenso de aspecto quístico en el segmento hepático II de 18 mm. Nódulo ovalado con densidad tejido adiposo en el espesor del la cúpula diafragmática izquierda, de aproximadamente 13 mm en el plano axial, posiblemente lipoma.

IMPRESIÓN:
Moderado derrame pleural izquierdo, por sus características probablemente corresponda a un exudado.